Tomografía computada de tórax
Antecedentes clínicos: Fibrosis pulmonar. Se cuenta con tomografía del 24 de febrero del 2015 para comparar.
Descripción de hallazgos: Tráquea y bronquios permeables. En las bases pulmonares persisten las calcificaciones nodulares que siguen los septos y la superficie pleural, descritos en estudio anterior, sin cambios. También persisten las leves dilataciones bronquiales. No se han agregado focos de condensación o nódulos sospechosos. Corazón de tamaño normal. Aorta y arteria pulmonar de calibre conservado. Placas de ateroma en la pared aórtica y arterias coronarias. No se observan adenopatías hiliares o mediastínicas.
Impresión: Leves bronquiectasias basales. Signos de osificación pulmonar sin cambios. Aterosclerosis aórtica y coronaria.